TOMOGRAFÍA COMPUTADA DE TÓRAX

HALLAZGOS:
Árbol traqueo-bronquial principal permeable. Pulmones sin imágenes de condensación ni nódulos sospechosos. Algunas opacidades en vidrio esmerilado peribroncovasculares en el segmento posterior del lóbulo superior derecho. Superficie plaural y pericardio sin alteraciones. Corazón de tamaño normal. Grandes vasos mediastínicos de calibre y trayecto conservados. Adenopatía axilar izquierda, de 25 mm en su eje mayor. Esqueleto torácico sin lesiones traumáticas ni infiltrativas evidentes. Tejido tímico en el espacio prevascular del mediastino. HALLAZGOS: Opacidades en vidrio esmerilado pulmonares derechas, de aspecto inflamatorio - infeccioso. Adenopatía axilar derecha, inespecífica.